Tomografía computada de tórax
Descripción de hallazgos: Vía aérea central permeable. Masa con bordes espiculados en segmento basal posterior del LID, de leve mayor tamaño que examen previo. Persisten nódulos sólidos en pulmón derecho con ligero aumento de tamaño de 2 mm. Existen nuevos nódulos sólidos con base pleural en el segmento posterior del LSD y en el segmento anterior del LID de 13 y 6 mm respectivamente. Nódulo sólido de similares características que mide 14 mm en el segmento posterior del LID que no estaba presente en el examen anterior. Extenso engrosamiento concéntrico y nodular pleural izquierdo, que tiene un espesor mayor a 1 cm y presenta áreas de baja atenuación que pueden corresponder a zonas de necrosis. Derrame pleural masivo izquierdo con colapso completo del LII y parcial del LS, sin desviación del mediastino. Aorta permeable, de calibre normal. Tronco de la arteria pulmonar mide 33 mm. Corazón de tamaño normal. No se observan linfonodos mediastínicos mayores de 10 mm. Persisten lesiones osteoblásticas vertebrales con leve aumento de tamaño respecto a examen previo. Reservorio de quimioterapia con catéter con extremo en vena cava superior.
Impresión diagnóstica: Masa pulmonar derecha neoplásica con leve aumento de tamaño asociada a implantes secundarios nodulares en mayor cantidad que en examen anterior. Engrosamiento pleural nodular a izquierda compatible con implantes secundarios de nueva aparición. Derrame pleural masivo izquierdo con colapso pulmonar. Signos de hipertensión pulmonar. Lesiones osteoblásticas del esqueleto torácico. Catéter de QMT bien posicionado.